Informe de TC de tórax

Hallazgos:
Tráquea y bronquios permeables y de calibre normal. Pequeño traqueocele derecho de 7 mm. No se observan focos de consolidación ni nódulos. Grandes vasos de configuración normal. La aorta ascendente mide 29 mm y la descendente 24 mm. El tronco de la arteria pulmonar mide 21 mm. Corazón de tamaño normal. Linfonodos mediastínicos sin alteración.

Impresión:
Pequeño traqueocele derecho.